Tomografía computada de tórax

Antecedentes clínicos:
Derrame pleural bilateral.

Hallazgos:
Vía aérea principal permeable. Tubo traqueal a 45 mm de la carina. No se observa neumotórax. Derrame pleural bilateral moderado, mayor a derecha, sin signos de complicación. Atelectasia de gran parte de los lóbulos inferiores. No se observa condensaciones ni nódulos sospechosos. Grandes vasos mediastínicos permeables. Aumento de calibre de la aorta ascendente, mide 42 mm. Corazón de tamaño conservado, no se observa derrame pericárdico. Linfonodos paracardíacos derechos de hasta 7 mm. Catéter yugular derecho con extremo distal en vena cava superior. Sonda enteral avanzada a abdomen. Esqueleto torácico sin lesiones infiltrativas.

Impresión:
Moderado derrame pleural bilateral, mayor a derecha. Atelectasia de lóbulos inferiores. Dilatación de aorta ascendente.